Informe de TC de tórax
Hallazgos: Tapón mucoso en el bronquio intermedio extendiéndose hacia el bronquio lobar inferior derecho y bronquios segmentarios, con focos de condensación con componente atelectásico en este lóbulo. También se observa algunas imágenes centro lobulillares en árbol en brote en el parenquima adyacente que sugieren componente infeccioso asociado. Imágenes centro lobulillares de similares características se observan en el segmento apical del lóbulo superior derecho. Tubo endotraqueal en posición adecuada. Sonda trans esofágica avanzada hasta estómago. Cámaras cardiacas de tamaño normal. No se observa derrame pleural. No se observa derrame pericárdico. Línea venosa en vena cava superior.
Impresión diagnóstica: Tapón mucoso del bronquio intermedio y signos sugerentes de focos infecciosos en el lóbulo inferior derecho y en el lóbulo superior derecho.